TC de tórax
Hallazgos: Tráquea y bronquios principales permeables. Pequeño traqueocele subcarinal, no complicado. No se identifican imágenes de condensación ni nódulos sospechosos. Superficies pleurales y pericardio sin alteraciones. Grandes vasos mediastínicos de calibre y trayecto normal. Corazón de tamaño normal. No se identifican adenopatías mediastínicas ni hiliares. Esqueleto torácico sin lesiones agresivas evidentes. Nódulos tiroideos derechos, con uno de mayor tamaño de 12 mm.
Impresión: Nódulos tiroideos derechos, que pueden ser mejor caracterizados con ecografía.